INFORME DE TC DE TÓRAX

DESCRIPCIÓN DE HALLAZGOS:
Se observa atelectasia global del lóbulo superior derecho, con completa amputación del bronquio por una masa central heterogénea que forma un todo continuo con un conglomerado de adenopatías mediastínicas. Dicha masa y el conglomerado de adenopatías comprime el bronquio fuente derecho y la tráquea distal. El segmento proximal de la tráquea se observa también comprimido por un conglomerado de adenopatías cervicales. El conglomerado de adenopatías mediastínicas sobrepasa la línea media, comprometiendo mediastino anterior y la región aortopulmonar, El esófago cervical e intratorácico se observa también comprimido y desplazado a izquierda por las adenopatías anteriormente descritas. Numerosos nódulos pulmonares bilaterales, los mayores visibles a derecha se encuentran en el segmento basal posterior alcanzando 8 mm y a izquierda en el segmento ápico-posterior de hasta 6 mm aproximadamente. Imagen de enfisema paraseptal basal derecho. Vasos mediastínicos de calibre y trayecto conservado. No se identifica derrame pleural.

IMPRESIÓN:
Extensa lesión neoplásica que compromete el lóbulo superior derecho con compromiso mediastínico ipsi y contralateral, con obstrucción completa del bronquio lobar y parcial de la traquea y bronquio fuente derecho. Nódulos pulmonares bilaterales compatibles con metástasis,